Informe de TC de tórax
Hallazgos: Árbol tráqueo-bronquial principal permeable, con secreciones en el bronquio principal derecho. Tubo traqueal a 21 mm de la carina. Tubo de drenaje izquierdo con su extremo aproximadamente a la altura del arco aórtico y drenaje pigtail izquierdo bien situado. Derrame pleural izquierdo loculado, con disminución de tamaño el lóculo del tercio inferior del hemitorax izquierdo pero persistiendo de similar tamaño los 2 lóculos del tercio superior en comparación al examen previo. Moderado derrame pleural a derecha, mayor que en examen previo. Condensación y atelectasia de ambos lóbulos inferiores y del gran parte del lóbulo superior izquierdo permaneciendo ventilados el segmento anterior y parte de la língula, con mayor componente de condensación en comparación a examen previo. Atelectasia subsegmentaria del segmento posterior del lóbulo superior derecho, menor que en examen previo. Corazón de tamaño conservado. No se observa derrame pericárdico. Grandes vasos mediastínicos permeables con el tronco de la arteria pulmonar aumentado de calibre de 33 mm. Catéteres venosos bilaterales con sus extremos en la vena cava superior. No se observa linfonodos mediastínicos aumentados de tamaño. Tiroides heterogénea, de aspecto nodular. No se observa lesiones óseas destructivas.
Impresión diagnóstica: Derrame pleural loculado a izquierda con disminución de tamaño del lóculo inferior y persistencia de los lóculos superiores de similar tamaño. Moderado a derrame pleural a derecha, mayor que en examen previo. Condensación y atelectasia de lóbulos inferiores y parte del lóbulo superior izquierdo, mayor que en examen previo. Atelectasia subsegmentaria del lóbulo superior derecho, menor que en examen previo. Resto del examen sin cambios significativos.